HALLAZGOS: Árbol traqueo-bronquial principal permeable. No se observa imágenes de condensación. Pequeño nódulo subpleural, de 3 mm en el segmento basal-posterior del lóbulo inferior derecho (imagen 215) Superficies pleurales sin alteraciones. No se observa derrame pleural Pericardio fino. Corazón de tamaño normal. Grandes vasos mediastínicos de trayecto y calibre conservados. No se observa linfonodos mediastínicos aumentados de tamaño. No se observa lesiones óseas traumáticas ni infiltrativas.
IMPRESIÓN: Pequeño nódulo subpleural derecho, con características sugerentes de linfonodo intrapulmonar.